Informe de TC de tórax

Hallazgos:
Arbol tráqueo bronquial permeable. Tubo traqueal a nivel de la carina. Derrame pleural bilateral, de leve cuantía. Condensación global del lóbulo inferior izquierdo, además disminuido de volumen. Condensación laminar periférica en el lóbulo inferior derecho posiblemente por atelectasia pasiva. Pequeño focos periféricos aislados en el segmento basal anterior de LID y segmento apicoposterior del LSI. Enfisema centro lobulillar bilateral de predominio en lóbulos superiores. Corazón de tamaño aumentado. Derrame pericárdico de leve cuantía. El tronco de la arteria pulmonar mide 24 mm. No se identifica trombos centrales. Catéter de arteria pulmonar insinuandose en rama segmentaria del LSD. No se observa linfonodos mediastínicos aumentados de tamaño. Esqueleto torácico sin lesiones significativas.

Impresión:
Condensaciones en ambas bases pulmonares. Leve derrame pleural bilateral. Cardiomegalia. Derrame pericárdico. Enfisema centro lobulillar.